TC de tórax
Hallazgos: Árbol traqueo-bronquial principal permeable. Leve dilatación bronquial en el lóbulo medio. No se observa imágenes de condensación ni nódulos mayores de 5 mm. Enfisema paraseptal y centro-lobulillar aislado. Superficies pleurales y pericardio sin alteraciones. Corazón de tamaño conservado. Grandes vasos mediastínicos de trayecto y calibre normales. No se observan linfonodos mediastínicos aumentados de tamaño. Linfonodos calcificados subcarinales y en el hilio pulmonar izquierdo. Esqueleto torácico sin lesiones infiltrativas. Pequeñas imágenes hiperdensas en el octavo arco costal posterior izquierdo, con aspecto de focos de enostosis. Nódulo bien delimitado con densidad de tejido adiposo en el espesor de músculos de la pared torácica lateral derecha de 19 mm, posiblemente lipoma.
Impresión: Examen sin evidencias de diseminación de primario conocido. Mínimo enfisema pulmonar. Bronquiectasias cilíndricas aisladas en el lóbulo medio.